Tomografía computada de tórax
Hallazgos: Árbol traqueo-bronquial principal permeable. Extensas opacidades en vidrio esmerilado, periféricas, algunas peribroncovasculares, y en todos los lóbulos pulmonares, con focos de condensación, predominantemente en los lóbulos inferiores y segmentos posteriores. No se observa derrame pleural. Corazón de tamaño normal. Superficie pericárdica sin alteraciones. Placas de ateroma calcificadas en arterias coronarias. Grandes vasos mediastínicos de calibre normales. Placas de ateroma calcificadas en el arco aórtico. No se observan linfonodos mediastínicos ni axilares aumentados de tamaño. En el esqueleto torácico no se observan lesiones óseas destructivas. Cambio degenerativos dorsales. En los cortes visibles de abdomen se observa un cálculo de 14 mm en la vesícula biliar.
Impresión: Neumonía multifocal, con hallazgos altamente sospechosos de neumonía por COVID-19. Ateromatosis aórtica y en arterias coronarias. Colecistolitiasis.